Informe de TC de tórax
Hallazgos: Árbol tráqueo-bronquial principal permeable. Pulmones bien insuflados, sin imágenes de condensación. Persisten los nódulos pulmonares en los segmentos apicoposterior y anterior del lóbulo superior izquierdo mide 2 mm (imagen 44) y 5 mm (imagen 76) respectivamente, sin cambios significativos respecto al examen previo. No se identifican nuevos nódulos. Grandes vasos mediastínicos de trayecto y calibre normal. No se observa derrame pleural ni pericárdico. No se observa linfonodos mediastínicos aumentados de tamaño. Corazón de tamaño normal. Esqueleto óseo sin evidencia de lesiones destructivas ni infiltrativas. Reservorio de quimioterapia en pectoral izquierdo con catéter con su extremo distal en vena cava superior.
Impresión: Control de Linfoma no Hodgkin. Nódulos pulmonares izquierdos sin cambios respecto al examen previo.